TOMOGRAFÍA COMPUTADA DE TÓRAX

DESCRIPCIÓN DE HALLAZGOS:
Arbol traqueobronquial principal de calibre conservado y permeable. Múltiples focos de condensación bilateral y áreas de atenuación en vidrio esmerilado de predominio en lóbulo superior derecho con distribución al azar. En zonas de menor compromiso se identifica densidades centrolobulillares en árbol en brote. No se observa derrame pleural ni neumotórax. Aorta torácica y troncos arteriales supraaórticos de calibre conservado. Algunas calcificaciones parietales a nivel del arco aórtico. Tronco de la arteria pulmonar dilatado de hasta 32 mm. Corazón de tamaño normal sin derrame pericárdico. No se observan linfonodos mediastínicos mayores a 10 mm.

IMPRESIÓN:
Los hallazgos descritos son compatibles con neumonia multifocal. Signos de hipertensión pulmonar.